TC DE TÓRAX

HALLAZGOS:
Examen técnicamente adecuado, con buena opacificación de la arteria pulmonar y sus ramas. Defecto de llene centrales que se extiende de la rama principal pulmonar derecha a rama interlobar, rama lobar superior y ramas segmentarias para el segmento posterior del lóbulo superior derecho y segmentarias basales ipsilaterales. Tronco de la arteria pulmonar de 24 mm de diámetro. Resto de los grandes vasos mediastínicos de calibre y trayecto normales. Ateromatosis parcialmente calcificada de la aorta. Cámaras cardiacas de tamaño conservado, con relación VD/VI < 1. Sin derrame pericárdico. No se observan linfonodos mediastínicos aumentados de tamaño. Superficies pleurales sin alteraciones. Árbol traqueo-bronquial principal permeable. Pulmones adecuadamente insuflados, vidrio esmerilado periférico en todos los lóbulos pulmonares de predominio basal, sin imágenes de condensación. No identifico nódulos sospechosos. Esqueleto torácico sin lesiones óseo de aspecto agresivo. Cambios degenerativos dorsales multisegmentarios con leve retrolistesis de T12.

IMPRESIÓN DIAGNÓSTICA:
Tromboembolismo pulmonar agudo, sin signos de sobrecarga de cavidades derechas. Vidrio esmerilado periférico en todos los lóbulos pulmonares, inespecífico.